TC DE TÓRAX
HALLAZGOS: Árbol tráqueo-bronquial principal permeable. Opacidades en vidrio esmerilado y foco de condensación parcheadas, de predominio periférico y basal. No se observan nódulos sospechosos. Superficies pleurales y pericardio sin alteraciones. No se observa derrame pleural. Corazón de tamaño normal. No se observa derrame pericárdico. Tronco de la arteria pulmonar mide 33 mm. Como variante anatómica se identifica un origen común de la arteria innominada en la AC izquierda. El resto de los grandes vasos mediastínicos presentan trayecto y calibre normal. Adenopatías paratraqueal inferior derecha y subcarinal de hasta 12 mm.
IMPRESIÓN: Hallazgos altamente sugerentes de neumonía COVID 19. Dilatación del tronco de la arteria pulmonar.